TC de tórax

Descripción de hallazgos:
Vía aérea principal permeable. No se observa focos de condensación. Persisten adenopatías mediastínicas e hiliares derechas, las de mayor tamaño en la región subcarinal y en el hilio, presentan realce heterogéneo con centro hipodenso de aspecto necrótico y han aumentado de tamaño respecto a estudio previo, a modo de ejemplo la de mayor tamaño subcarinales miden 22 mm. (previamente medían 19 mm.) y las del hilio miden 20 mm. (previamente medían 15 mm.). La pared posterior del bronquio intermedio ha disminuido su espesor. En el área de densidad en vidrio esmerilado perihiliar derecha ha disminuido significativamente, así como los signos de edema intersticial del parénquima. Hay un tenue aumento de densidad en ambos campos pulmonares. Pequeño nódulo en anillo peribronquial de 4 mm en segmento basal posterior del LID. Desaparición del derrame pleural derecho. No se observa neumotórax. Grandes vasos mediastínicos de calibre y trayecto normales. Corazón de tamaño normal.

Impresión:
Adenopatías mediastínicas e hiliares con áreas de necrosis y de mayor tamaño que en estudio previo, plantean TBC ganglionar versus linfoma. Disminución de las opacidades pulmonares perihiliares derechas. Enfisema pulmonar leve.